TC DE TÓRAX

ANTECEDENTES CLÍNICOS:
Delirium, trastorno del lenguaje de dos semanas de evolución, anemia severa en estudio, no se cuenta con exámenes previos.

HALLAZGOS:
Examen muy limitado por artefacto de movimiento respiratorio y adquisición en espiración. Vía aérea principal permeable. Vidrio esmerilado y pequeños focos de condensación parcheados bilaterales que comprometen todos los lóbulos, tanto centrales como periféricos, con predominio en las bases. No se observa derrame pleural. Grandes vasos mediastínicos de calibre conservado. Calcificaciones parietales aórticas y en troncos supraaórticos. Corazón de tamaño normal. Calcificaciones coronarias. No se observa derrame pericárdico. Hernia hiatal, con fondo gástrico ascendido el tórax. Sin lesiones óseas de carácter agresivo.

IMPRESIÓN DIAGNÓSTICA:
Neumonía multifocal bilateral. Ateromatosis aortocoronaria. Hernia hiatal.